Tomografía computada de tórax
Hallazgos: Traquea y bronquios principales permeables Adenopatías mediastínicas paratraqueales y en ventana aortopulmonar Extenso derrame pleural izquierdo con niveles hidroaéreos y presencia de tabiques y realce pleural tras la administración de contraste, con las características de un empiema, que determina un atelectasia casi completa del pulmón ipsilateral. También se observa focos de relleno alveolar parcheados en la periferia del lóbulo superior derecho. Ascenso hemidiafragmatico izquierdo.